Informe de TC de tórax
Descripción de hallazgos: Árbol traqueo-bronquial principal permeable. No se observan imágenes de condensación ni nódulos. Bandas atelectasias subsegmentarias basal izquierda. Superficies pleurales y pericardio sin alteraciones. Corazón de tamaño normal. Grandes vasos mediastínicos de trayecto y calibre normales. Tronco de la arteria pulmonar mide 20 mm No se observan linfonodos mediastínicos aumentados de tamaño. Glándula tiroides sin alteraciones. Esqueleto torácico sin lesiones traumáticas ni infiltrativas evidentes. Cambios degenerativos disco osteofitarios multisegmentarios.
Impresión diagnóstica: Examen sin hallazgos de significado patológico.